TC de tórax

Descripción de hallazgos:
Arbol traqueobronquial principal permeable. Grandes vasos mediastínicos de trayecto y calibre normal. Pulmones adecuadamente insuflados sin imágenes de condensación. Nódulo pulmonar de 4 mm en el segmento ápico posterior del lóbulo superior izquierdo. Nódulo pulmonar de 4 mm en el segmento lateral del lóbulo inferior izquierdo. No se observan los nódulos descritos en el segmento anterior del lóbulo superior derecho y en el segmento lateral del lóbulo inferior derecho. No se observa derrame pleural ni neumotórax. Linfonodos mediastínicos de tamaño normal. Corazón de tamaño normal. No se observa derrame pericárdico. Catéter venoso central con extremo distal en vena cava superior.

Impresión:
Nódulos pulmonares en los segmentos lateral de lóbulo inferior izquierdo y ápico-posterior del lóbulo superior izquierdo estable respecto a examen previo. Han desaparecido los nódulos en el segmento anterior del lóbulo superior derecho y en el segmento lateral del lóbulo inferior derecho.